INFORME DE TC DE TÓRAX
HALLAZGOS: Artefactos de movimiento. Árbol tráqueo-bronquial principal permeable. Secreciones en tráquea que se movilizan parcialmente con la tos. Engrosamiento bronquial bilateral. Aorta ascendente de 33 mm de diámetro. Aorta descendente de 27 mm de diámetro. Tronco arteria pulmonar de 39 de diámetro. Pulmones bien insuflados, sin imágenes de condensación ni nódulos. Opacidades de aspecto residual en ápices pulmonares. Areas de menor atenuación y con disminución de la vascularización. Derrame pleural bilateral marginal. No se observan linfonodos mediastínicos aumentados de tamaño. Corazón prominente en las cavidades derechas. Placas cálcicas en aorta y coronarias. Litiasis biliar.
IMPRESIÓN: Engrosamiento bronquial y patrón en mosaico sugerente de obstrucción de la vía aérea distal. Aumento de calibre del tronco de la arteria pulmonar y prominencia de las cavidades derechas sospechoso hipertensión pulmonar. Derrame pleural marginal. Aterosclerosis aórtica y coronaria.